Descripción de hallazgos:
Examen técnicamente adecuado, con buena opacificación de la arteria pulmonar y sus ramas. No se observan defectos de llene en el árbol arterial pulmonar compatibles con trombos. Tronco de la arteria pulmonar de 32 mm de diámetro. Corazón aumentado de tamaño, con relación VD/VI < 1, similar a estudio previo. mínimo derrame pericárdico Aorta ascendente con diámetro próximo de 38 mm, similar a estudio previo. Ateromatosis calcificada en aorta, vasos supraaórticos y arterias coronarias. No se observan linfonodos mediastínicos aumentados de tamaño. Árbol traqueo-bronquial principal permeable. Áreas en vidrio esmerilado peribroncovasculares, de predominio central y mayor a derecha.. Leve derrame pleural derecho, densidad líquida. Cambios degenerativos en columna vertebral.

Impresión diagnóstica:
Examen sin evidencias de tromboembolismo pulmonar. Hallazgos descritos son atípicos para neumonía por COVID19 y son sugerentes de congestión pulmonar. Leve derrame pleural derecho. Cardiomegalia, sin cambios. Mínimo derrame pericárdico. Dilatación de la aorta ascendente. Dilatación de la arteria pulmonar, sin cambios. Ateromatosis aortocoronaria y de vasos supraaórticos